TC de tórax
Hallazgos: Examen limitado por moviendo respiratorio y estudio adquirido en espiración. Vía aérea principal permeable. Ha aparecido condensación y atelectasia parcial de los lóbulos inferiores. Moderado derrame pleural bilateral de mayor cuantía que en estudio previo. Grandes vasos mediastínicos de calibre conservado, con placas de ateromas calcificadas parietales aórticas y en troncos supraaórticos. Aumento de tamaño de las aurículas. Actualmente no se observa derrame pericárdico. Calcificaciones en arterias coronarias. Linfonodos mediastínicos de tamaño conservado. Pequeña hernia hiatal por deslizamiento y pequeña hernia diafragmática posterior derecha con contenido adiposo. Catéter venoso yugular derecho con extremo en vena cava superior. Sonda enteral con extremo infradiafragmático.
Impresión: Condensación y atelectasia parcial de los lóbulos inferiores. Moderado derrame pleural bilateral de mayor cuantía que en estudio previo. Ateromatosis cálcica aórtica, de troncos supraaórticos y de arterias coronarias. Cardiomegalia con crecimiento de las aurículas.